TC de tórax
Hallazgos: Árbol traqueo-bronquial lesiones permeable. El derrame pleural derecho de moderada cuantía se encuentra loculado y ha aumentado significativamente, se asocia a cambios inflamatorios de la pleura parietal y visceral. Tubo de drenaje pleural bien posicionado, en receso posterior. Atelectasia de gran parte del lóbulo inferior derecho y parcial del lóbulo medio. No se observa focos de condensación. El nódulo sólido del segmento anterior del lóbulo superior izquierdo (63) ha disminuido levemente de tamaño, mide 8 mm (previo 11 mm). Se observa otra imagen nodular en ubicación subpleural en el mismo segmento, adyacente al arco aórtico (96) que también ha disminuido de tamaño, mide 5 milímetros (previo 6 mm). No se observa derrame pericárdico. No se identifica adenopatías. Grandes vasos mediastínicos de trayecto y calibre normal. Ateromatosis cálcica de la aorta. Corazón tamaño normal, con calcificación de la válvula aórtica. Esqueleto torácico sin lesiones. Pequeña hernia hiatal por deslizamiento.
Impresión: Derrame pleural derecho moderado complicado. Atelectasias derechas. Disminución de tamaño de los nódulos pulmonares del lóbulo superior izquierdo. Ateromatosis cálcica de la aorta. Hernia hiatal.